Tomografía computada de tórax
Descripción de hallazgos: Examen técnicamente adecuado, con buena opacificación de la arteria pulmonar y sus ramas. No se observan defectos de llene en el árbol arterial pulmonar compatibles con trombos. Tronco de la arteria pulmonar de 22 mm de diámetro. Cámaras cardiacas de tamaño conservado, con relación VD/VI < 1. Ateromatosis coronaria. Mínimo derrame pericárdico. Grandes vasos mediastínicos de trayecto y calibre habitual. Circulación colateral en las partes blandas paravertebrales cervicodorsales asociado a aparente falta de representación de la vena subclavia izquierda. Adenopatía hiliar derecha de 10 mm. Árbol traqueo-bronquial principal permeable. Tapones mucosos en el bronquio del segmento basal medial del lóbulo inferior derecho y en bronquio para segmento apicoposterior del LSD. Pequeños focos de condensación en los segmentos superior y basal posterior - medial del lóbulo inferior derecho, adyacente al cual se identifica una imagen redondeada hipodensa, de aproximadamente 30 UH y 50 x 67 de x 38 mm, que impresiona no realzar en fase levemente más tardía, no presente en estudios previos. Finas bandas atelectásicas basales izquierdas. Esqueleto torácico sin lesiones descartar lesión. Reservorio de quimioterapia del tejido celular subcutáneo superficial a la región pectoral izquierda.
Impresión diagnóstica: Pequeños focos de condensación en lóbulo inferior derecho, asociado a tapones mucosos. La lesión hipodensa descrita adyacente a foco de condensación, pudiese corresponder a derrame pleural loculado. Circulación colateral paravertebral, asociado a falta de representación y contenido hipodensa en la vena subclavia izquierda compatible con trombosis. Mínimo derrame pericárdico. Ateromatosis coronaria.